HALLAZGOS: Tráquea y bronquios principales permeables. Alteración de la arquitectura pulmonar caracterizada por opacidades lineales, reticulares, y bronquiectasias por tracción, de predominio basal, sin panal. Foco de fibrosis paramediastínica en relación a lóbulo superior del campo pulmonar izquierdo. Calcificación de la aorta y arterias coronarias, calcificación del anillo valvular de la mitral y en la aorta. No observo adenopatías mediastínicas. No hay derrame pleural ni pericárdico. La estructura ósea no muestra lesiones destructivas.
IMPRESIÓN: Enfermedad pulmonar intersticial, con patrón de posible UIP. Fibrosis paramediastínica del lóbulo superior izquierdo, posiblemente secuela de radioterapia. Ateromatosis cálcica aórtica y coronaria.